Hallazgos:
Tráquea y bronquios permeables. Atelectasia cicatricial en ambos lóbulos superiores en las regiones apicales, asociado a bronquiectasias. No se observan focos de condensación. Nódulo de 5 mm en el segmento basal lateral del lóbulo inferior izquierdo. No se observa derrame pleural. Áreas de menor densidad del parénquima pulmonar, con aspecto de cambios obstructivos de la vía aérea distal. Grandes vasos de trayecto y calibre conservado. Corazón de tamaño normal. Pericardio sin alteraciones. Linfonodos hiliares y mediastínicos de tamaño normal. No se observan lesiones óseas destructivas.

Impresión:
Secuela de tuberculosis en los lóbulos superiores. Pequeño nódulo pulmonar basal izquierdo de naturaleza indeterminada.